Informe de TC de tórax
Descripción de hallazgos: Árbol traqueobronquial principal permeable con algunas secreciones en bronquio principal izquierdo. Pulmones hipoinsuflados, con múltiples focos de condensación y algunas áreas de atenuación mide esmerilado de predominio periférico, en algunos con morfología redondeada, que comprometen todos los lóbulos pulmonares, en mayor medida en lóbulos superiores. Opacidad en vidrio esmerilado periférica en situación dependiente en ambos lóbulos inferiores, probablemente por hipoventilación. Leve cantidad de enfisema centrolobulillar y paraseptal en lóbulos superiores. Superficie pleural y pericardio sin alteraciones. Grandes vasos mediastínicos de trayecto y calibre normal. Ateromatosis aórtica y coronaria. Corazón de tamaño normal. No se identifica linfonodos mayores de 10 mm. No se observan lesiones óseas de aspecto agresivo. Las porciones visibles del abdomen se identifica disminución difusa de la densidad hepática, colecistolitiasis y una lesión hipodensa de aspecto quística renal izquierda de 29 mm… im
Impresión: Neumonía multifocal con patrón sugerente de COVID-19. Leve enfisema pulmonar bilateral. Ateromatosis aórtica y coronaria. Esteatosis hepática. Colecistolitiasis. Lesión de aspecto quística renal izquierda.